TC de tórax

Hallazgos:
Árbol traqueo-bronquial principal permeable. Algunas imágenes de impactación mucosa bronquial bilaterales. Pulmones hiperinsuflados, presentando de atelectasias subsegmentarias en lóbulo medio y língula, alguna opacidades centrolobulillares agrupadas en el segmento posterior del lóbulo superior derecho, y segmento medial del lóbulo medio. La adquisición en espiración muestra atrapamiento aéreo prácticamente difuso en ambos campos. Superficies pleurales y pericardio sin alteraciones. Corazón de tamaño normal. Ateromatosis cálcica coronaria. Grandes vasos mediastínicos de trayecto y calibre normales. Leve ateromatosis calcificada aórtica y de vasos supraaórticos. Adenopatía paratraqueal inferior izquierda de hasta 11 mm de aspecto inespecífico. Esqueleto torácico sin lesiones.

Impresión:
Hallazgos sugerente de alteración difusa de la vía aérea con patrón de bronquiolitis obliterativa, pequeños focos de bronquiolitis exudativa en lóbulo superior derecho y lóbulo medio. Ateromatosis calcificada aortocoronaria.